Tomografía computada de tórax
Descripción de hallazgos: Árbol traqueo-bronquial principal permeable. Múltiples focos parcheados de condensación y algunos de opacidades en vidrio esmerilado que comprometen todos los segmentos pulmonares, tanto peribroncovasculares como periféricos, algunos con distribución perilobulillar. Superficies pleurales y pericardio sin alteraciones. Cisura accesoria en el lóbulo inferior derecho, como variante anatómica. Corazón de tamaño normal. Calcificaciones coronarias. Dilatación del tronco de la arteria pulmonar, mide 33 mm. Resto de los grandes vasos mediastínicos de trayecto y calibre normales. No se observan linfonodos mediastínicos ni axilares aumentados de tamaño. Esqueleto torácico sin lesiones infiltrativas ni traumáticas. Dos lesiones hipodensas de hasta 29 mm en el lóbulo hepático izquierdo de aspecto quístico. Nódulo suprarrenal izquierdo de 21 mm y densidad de -1 UH, compatible con adenoma.
Impresión: Hallazgos tomográficos muy sugerentes de neumonía por COVID-19. Dilatación del tronco de la arteria pulmonar. Ateromatosis coronaria.